Hallazgos:
Árbol traqueo-bronquial principal permeable. Pulmones sin imágenes de condensación ni nódulos. Atelectasias subsegmentarias bibasales. No se observa derrame pleural ni neumotórax. Corazón de tamaño normal. Pericardio sin alteraciones. Grandes vasos mediastínicos de trayecto y calibre normales. No se observan linfonodos mediastínicos aumentados de tamaño. Una adenopatía axilar izquierda de 10 mm en su eje mayor, de morfología conservada, de forma ovalada e hilio adiposo. Esqueleto torácico sin lesiones.

Impresión:
Sin hallazgos patológicos significativos.